Hallazgos:
Tumor de recto superior, etapificación. Hallazgos. Vía aérea principal permeable. No se observa condensaciones ni nódulos pulmonares. Densidades en banda con nódulos calcificados en los lóbulos superiores, de predominio izquierdo, de aspecto cicatricial. No se observa derrame pleural. Grandes vasos mediastínicos permeables y de calibre conservado. Algunas placas de ateroma no calcificadas parietales aórticas. Corazón de tamaño normal. No se observa derrame pericárdico. Hernia hiatal por deslizamiento, esófago con contenido líquido. Dilatación de las estructuras venosas que rodean el esófago distal. No se observaron adenopatías ni lesiones óseas destructivas. Calcificación puntiforme mamaria izquierda. Pequeño nódulo hipodenso tiroideo derecho de 7 mm.

Impresión diagnóstica:
Sin evidencia de diseminación torácica. Hernia hiatal. Várices periesofágicas. Ateromatosis aórtica. Pequeño nódulo tiroideo derecho.